DESCRIPCIÓN DE HALLAZGOS: Examen técnicamente adecuado, con buena opacificación de la arteria pulmonar y sus ramas. No se observan defectos de llene en el árbol arterial pulmonar compatibles con trombos. Tronco de la arteria pulmonar de 25 mm de diámetro. Cámaras cardiacas de tamaño conservado, con relación VD/VI < 1. Grandes vasos mediastínicos de trayecto conservado. Placas de ateroma de la aorta torácica y de los troncos arteriales supraaórticos, algunas de ellas calcificadas. No se observan linfonodos mediastínicos aumentados de tamaño. Esófago prominente con contenido líquido. Derrame pleural derecho de severa cuantía, asociado a atelectasia de los lóbulos inferior y superior ipsilaterales. Pericardio sin alteraciones. Árbol traqueo-bronquial principal permeable. Divertículo traqueal derecho que mide 19 mm.
IMPRESIÓN: Examen sin evidencias de tromboembolismo pulmonar. Derrame pleural derecho de severa cuantía asociado a atelectasia de los lóbulos superior e inferior derechos. Ateromatosis cálcica de la aorta.